TC de tórax

Hallazgos:
Tubo traqueal a 27 mm de la carina, en posición baja. Árbol tráqueo bronquial principal permeable. Escasas secreciones en bronquio fuente derecho. Extensos focos de condensación y vidrio esmerilado en ambos lóbulos superiores, y otros dos pequeños focos de condensación en el lóbulo medio y língula. Algunas calcificaciones parenquimatosas en pulmón izquierdo. Moderado derrame pleural bilateral y condensación - atelectasia parcial del lóbulo inferior derecho y lobar inferior izquierda. No se observa derrame pericárdico. Grandes vasos mediastínicos de calibre conservado. Escasas placas de ateroma calcificadas aórticas. Corazón de tamaño conservado. No se identifican linfonodos mediastínicos aumentados de tamaño. Sonda enteral del extremo distal avanzada al abdomen. Esqueleto torácico sin lesiones infiltrativas ni traumática evidentes.

Impresión:
Focos de condensación en ambos lóbulos superiores de aspecto inflamatorio-infeccioso. Moderado derrame pleural bilateral, con atelectasias - condensación lobar inferior izquierda y parcial del lóbulo inferior derecho. Ateromatosis aórtica.